Informe de TC de tórax

Hallazgos:
Árbol traqueo-bronquial principal permeable. Leve aumento de patrón reticular de predominio subpleural y en las bases de ambos lóbulos inferiores, con componente de fibrosis (bronquiolectasias por tracción). Pequeños nódulos pulmonares bilaterales estables en tamaño. No se observa nódulos pulmonares sospechosos. Superficies pleurales y pericardio sin alteraciones. Corazón de tamaño normal. Grandes vasos mediastínicos de trayecto y calibre normales. Placa parietal calcificada en el origen de la arteria subclavia izquierda, sin cambios. No se observan linfonodos mediastínicos aumentados de tamaño. Espondilosis dorsal. Foco de enostosis de 6mm en cuerpo vertebral de D4.

Impresión diagnóstica:
Leve aumento de patrón reticular con características de fibrosis inicial. Nódulos pulmonares menores a 4mm, sin cambios respecto a estudio previo. Leve ateromatosis subclavia izquierda.